TC de tórax
Hallazgos: Vena subclavia derecha de calibre conservado. Vena yugular interna derecha de pequeño calibre, permeable. Vena yugular interna izquierda permeable, de buen calibre con un catéter de de doble lumen en su interior. La vena subclavia izquierda se ve permeable. El tronco venoso braquiocefálico venoso derecho presenta significativa estenosis, aunque se demuestra permeable por paso del medio de contraste hacia distal. El tronco venoso braquiocefálico izquierdo presenta estenosis, con su lumen proximal completamente ocupado por el catéter venoso. La vena cava superior es permeable y de buen calibre. Presencia de colaterales venosas subcutáneas, aumento de calibre de vena yugulares externas, la vena ácigos y mamaria interna derechas. Corazón de tamaño normal, aorta torácica elongada, tortuosa y con ateroma cálcico, placa de superficie irregular y polipoideas en la curvatura mayor del arco aórtico. Arteria pulmonar de calibre normal, escaso material lineal en la ramificación de arteria del lóbulo inferior derecho, consistente con secuelas de tromboembolismo, no observo tromboembolismo actual. Aumento de tamaño de glándula tiroides con varios nódulos, algunos de ellos calcificados. Tráquea y bronquios principales permeables. Parénquima pulmonar poco insuflados, con mínimo enfisema en lóbulos superiores, opacidad hipo ventilatoria basal posterior bilateral.
Impresión: Estenosis de troncos venosos braquiocefálicos derecho e izquierdo con presencia de colaterales venosas regionales. Ateromatosis parcialmente calcificada de la aorta torácica con placas polipoideas en el arco. Secuelas de tromboembolismo pulmonar a derecha (no reciente).